Informe de TC de tórax
Hallazgos: Árbol tráqueo bronquial principal permeable. No se observan imágenes de condensación. El nódulo pulmonar descrito en la língula ha disminuido de tamaño, actualmente mide 5 mm (Imagen 162). No se observan otros nódulos pulmonares. Se observa pequeña imagen quística en el segmento basal posterior del lóbulo inferior izquierdo de 9 mm, sin cambios con respecto al estudio previo. Superficies pleural sin alteraciones. Corazón de tamaño normal. No se observa derrame pericárdico. Grandes vasos mediastínicos de calibre y trayecto normal. Placas de ateroma calcificadas aórticas. No se observa linfonodos mediastínicos aumentados de tamaño. Restos de tejido tímico en mediastino anterior, sin cambios. Hernia hiatal con ascenso del fondo gástrico, sin cambios. Esqueleto torácico sin lesiones traumáticas ni infiltrativas evidentes. Calcificación mamaria derecha, inespecífica.
Impresión: Nódulo pulmonar izquierdo, sin cambios. Hernia hiatal. Ateromatosis aórtica.